Tomografía computada de tórax

Hallazgos:
Traquea y bronquios principales permeables. Pequeño divertículo traqueal posterior derecho Aorta y vasos supraaórticos de calibre conservados y permeables Arteria pulmonar y sus ramas principales de calibre conservados y permeables Corazón de tamaño normal. No hay derrame pericardico. Parenquima pulmonar de adecuada transparencia No se observan focos de condensación ni nódulos Derrame pleural laminar bibasal Atelectasia basal pasiva izquierda En ventana osea se observa resalte cortical en la porción posterior de la 5°, 6°, 7° y 9° costilla izquierda, no desplazadas